TC de tórax

Antecedentes clínicos de secuelas de TBC. Tos. Hallazgos. Tráquea y bronquios permeables. Bandas lineales pleuro parenquimatosa fibro retráctiles en ambos lóbulos superiores. Determina bronquiectasias y bronquiolectasias cilíndricas por tracción. Algunos tapones mucosos bilaterales. Leve retracción del mediastino hacia la izquierda. Múltiples granulomas calcificados pulmonares bilateral de predominio ambos lóbulos superiores de hasta 7 mm. Mosaico de perfusión difuso que se acentúa en la espiración compatible con atrapamiento aéreo. No hay evidencias de derrame pleural. Corazón de tamaño normal. Arteria pulmonar de calibre conservado. Dilatación aórtica en porción tubular ascendente de 43 mm. Placas de ateroma calcificadas en cayado aórtico y aorta torácica descendente, que evidencian calibre normal. Linfonodos calcificados en mediastino. No se identifican adenopatías. No se observan lesiones óseas normal. Cambios degenerativos de la columna dorsal.

Impresión:
Cicatrices retráctiles en ambos lóbulos superiores asociado a múltiples granulomas calcificados, concordante con secuelas de TBC. Signos de bronquiolitis constrictiva. Dilatación de la aorta ascendente.